Hallazgos:
Examen con artefacto de movimiento hacia las bases. Árbol traqueobronquial principal permeable. Cánula traqueal a 6 cm de la carina. Escasas secreciones en bronquio principal izquierdo. Disminución del volumen pulmonar, más evidente hacia los lóbulos inferiores. Respecto al estudio del 05/08/2020 se observa resolución de los focos de relleno alveolar y de pequeñas condensaciones de ambas bases pulmonares. Las densidades en vidrio esmerilado bilateral permanecen similares en extensión y distribución. No se han agregado nuevas opacidades pulmonares. Leve enfisema paraseptal y centrolobulillar, sin variación. Grandes vasos mediastínicos sin cambios. Vía venosa central izquierda inserción periférica con extremo distal en aurícula derecha. Corazón de tamaño normal. Pericardio fino, sin derrame. Discreto derrame pleural laminar bilateral. Linfonodos del mediastino menores de 10 mm. Sonda de alimentación con extremo distal en estómago. Nódulos tiroideos hipodensos, el mayor en lóbulo derecho de hasta 11 mm. El resto del examen sin nuevos hallazgos que consignar.

Impresión:
Discreta disminución de las imágenes de relleno alveolar hacia las bases, con persistencia sin variación significativa de las opacidades en vidrio esmerilado bilaterales. Derrame pleural bilateral laminar. Resto del estudio sin nuevos hallazgos.